TC de tórax

Descripción de hallazgos:
Árbol tráqueo-bronquial principal permeable. Divertículo traqueal. No se observa imágenes de condensación ni nódulos. Pleura sin alteraciones. Corazón de tamaño normal. Pericardio sin alteraciones. Grandes vasos mediastínicos de trayecto y calibre normal. No se observa linfonodos mediastínicos aumentados de tamaño. Esqueleto sin lesiones infiltrativas.

Impresión:
Examen sin hallazgos patológicos.